TOMOGRAFÍA COMPUTADA DE TÓRAX
HALLAZGOS: Tráquea y bronquios principales permeables. Pulmones bien insuflados, sin imágenes de condensación ni nódulos. Superficies pleurales y pericardio sin alteraciones. No hay derrame. Corazón de tamaño normal. Grandes vasos mediastínicos de trayecto y calibre normales. No se observan linfonodos mediastínicos, cervicales ni axilares aumentado de tamaño. Esqueleto torácico sin lesiones traumáticas ni destructivas.
IMPRESIÓN: Examen sin hallazgos patológicos.